Descripción de hallazgos: Árbol tráqueo-bronquial principal permeable. Grandes vasos mediastínicos de trayecto y calibre normal. No se observa derrame pleural. No se observa linfonodos mediastínicos aumentados de tamaño. Bandas atelectásicas bilaterales. Corazón de tamaño aumentado. Moderado derrame pericárdico Calcificaciones parietales aórticas y de arterias coronarias Suturas metálicas esternales indemnes. Columna dorsal sin hallazgos patológicos significativos